Antecedentes: Disección aórtica. Se cuenta con tomografía de septiembre del presente año para comparar que muestra un hematoma intramural aórtico.
Descripción de hallazgos: Aorta ascendente de trayecto y calibre conservado. El nacimiento de las arterias coronarias es normal. Ha disminuido significativamente la imagen de hematoma de la pared de la aorta que se extiende desde el cayado hasta la aorta abdominal visible. Llama la atención un aumento de densidad de la periferia de la pared aórtica que capta medio de contraste. En el cayado aórtico se observa una pequeña úlcera de 4 mm de grosor. El lumen aórtico se observa permeable y amplio. Las medidas de la aorta son las siguientes: Aorta ascendente 31 mm. Cayado: 29 mm. Aorta descendente proximal 39 mm. Aorta descendente distal 28 mm. Suprarrenal: 26 mm. Infrarrenal: 17 mm. Troncos supraaórticos permeables y de calibre conservado. Engrosamiento parietal leve. Arteria pulmonar de calibre conservado. Corazón de tamaño normal. No se observan adenopatías hiliares o mediastínicas. Tráquea y bronquios permeables. Parénquima pulmonar sin focos de condensación o nódulos sospechosos. Cisura ácigos como variante. No se observa derrame pleural. Estructura ósea sin lesiones destructivas o infiltrativas.
Impresión: Resolución parcial del hematoma aórtico. Leve dilatación de aorta descendente proximal. Pequeña úlcera aórtica en el cayado. Cambios inflamatorios en la periferia de la pared aórtica. Se sugiere controlar.